TC DE TÓRAX
DESCRIPCIÓN DE HALLAZGOS: Árbol tráqueo-bronquial principal permeable. Ateromatosis arco aórtico. Sin sombras de condensación ni nódulos. No se observa derrame pleural. Linfoadenopatías axilares derechas. Corazón de tamaño normal.
IMPRESIÓN: Examen sin hallazgos patológicos.